TC de tórax

Hallazgos:
Vía aérea principal permeable. No se observa focos de condensación ni nódulos sospechosos. Derrame pleural bilateral de leve - moderada cuantía, mayor a izquierda, con densidad líquida, sin signos de loculación y que determina atelectasias pasivas lobar inferior izquierda, parcial de la língula y de algunos segmentos basales del lóbulo inferior derecho. Corazón de tamaño normal. Dispositivo de marcapasos - DAI en región pectoral izquierda, con electrodos en aurícula derecha, ventrículo derecho y seno coronario. Mínima cantidad líquido pericárdico. Grandes vasos mediastínicos de calibre y trayecto normales. Mínimas calcificaciones parietales en aorta torácica descendente. Troncos vasculares supra aórticos permeables de calibre normal, con pequeña de placa de ateroma calcificada en arteria subclavia izquierda. No se observan linfonodos mediastínicos aumentados de tamaño. Esqueleto torácico sin lesiones infiltrativas evidentes.

Impresión:
Derrame pleural bilateral mayor a izquierda, con atelectasia lobar inferior izquierda y parcial del lóbulo inferior derecho. Mínima ateromatosis cálcica aórtica y de vasos supraaórticos.